TC de tórax
Descripción de hallazgos: Vía aérea principal permeable. Pulmones bien insuflados, sin imágenes de condensación ni nódulos sospechosos. Escasas imágenes de enfisema centrolobulillar No se observa derrame pleural. No se observa linfonodos mediastínicos aumentados de tamaño. Corazón y vasos mediastínicos de tamaño normal.
Impresión: Examen sin evidencia de compromiso intratorácico.